TC DE TÓRAX
HALLAZGOS: Examen técnicamente adecuado, con buena opacificación de la arteria pulmonar y sus ramas. No se observan defectos de llene en el árbol arterial pulmonar compatibles con trombos. Tronco de la arteria pulmonar de 24 mm de diámetro. Cámaras cardiacas de tamaño conservado, con relación VD/VI < 1. Calcificaciones coronarias y en el plano valvular aórtico. Aorta de trayecto conservado con extensas placas ateromatosas que comprometen el arco aórtico, la aorta descendente y dos vasos supra aórticos. Identificándose un saliente de en el aspecto proximal de la pared inferior del arco aórtico, sugerente de úlcera penetrante. Adenopatías subcarinales y paratraqueales inferiores de hasta 10 mm. Superficies pleurales y pericardio sin alteraciones. Árbol traqueo-bronquial principal permeable. Pulmones adecuadamente insuflados. Opacidades en vidrio esmerilado de distribución parcheada, de predominio en lóbulos superiores y base derecha. Finas bandas atelectásicas bibasales. No se identifican nódulos sospechosos. Secuela de fractura de los arcos costales posteriores del 7º y 10º arco costal posterior derecho y del 10º, 11º, y 12º arcos costales posteriores izquierdos. Espondilosis dorsal. Imagen quística renal izquierda parcialmente caracterizable.
IMPRESIÓN: Examen sin evidencia tromboembolismo pulmonar. Presencia de múltiples foco redondeados en vidrio esmerilado, de predominio en lóbulos superiores y basales. Hallazgos compatibles con neumonía COVID 19. Ateromatosis aórtica, asociada a imagen sugerente de úlcera penetrante. Controlar. Adenopatías subcarinales y paratraqueales inferiores. Imagen quística renal izquierdo parcialmente caracterizable.